Tomografía computada de tórax
Descripción de hallazgos: Tubo endotraqueal a 17 mm de la carina. Árbol traqueo bronquial principal permeable. Sonda enteral con extremo distal en estómago. Vía venosa ingresando por vía subclavia derecha y extremo distal en vena cava inferior. Moderado derrame pleural bilateral, asociado a condensaciones bi basales pasivas mayor a derecha. Resto el parénquima pulmonar sin alteraciones. No observo linfonodos mediastínicos aumentados de tamaño. Corazón de tamaño normal. Aorta alongada con algunas placas calcificadas en su pared En el lóbulo tiroideo derecho de 10 mm de diámetro mayor.
Impresión: Moderado derrame pleural bilateral asociado a condensaciones pasivas bi basales mayor a derecha. Ateromatosis calcica y elongación aortica. Nodulo tiroideo derecho parcialmente calcificado que se sugiere evaluar con ecografia.